TC DE TÓRAX

HALLAZGOS:
Pulmones levemente hipoinsuflados. No se observan focos de condensación pulmonar. No se identifican nódulos pulmonares. Pequeñas áreas de enfisemas aisladas en lóbulos superiores. Traquea y via aérea principal de calibre normal, permeable. Cámaras cardíacas de tamaño normal. El tronco de la arteria pulmonar mide 23 mm. No se observa defectos de llenado de sus ramas principales, lobares, segmentarias o subsegmentarias. La aorta ascendente mide 25 mm y la descendente 19 mm. No se observan adenopatías mediastínicas. Aorta, vena cava superior y troncos supraaórticos permeables, de calibre normal. No hay signos de derrame pulmonar o neumotórax. Tampoco derrame pericárdico.

IMPRESIÓN:
Examen sin evidencias de diseminación intratorácica, sin cambios respecto del último control.